TC de tórax

Hallazgos:
Examen técnicamente adecuado, con buena opacificación de la arteria pulmonar y sus ramas. No se observa defectos de llene en el árbol arterial pulmonar compatibles con trombos. Tronco de la arteria pulmonar de 26 mm de diámetro. Destaca brusca disminución de calibre de la rama de la arteria pulmonar para el lóbulo superior derecho, este último presenta menor densidad y menor calibre de las estructuras vasculares. Cámaras cardiacas con leve dilatación de las derechas. Ateromatosis aórtica y en troncos supraaórticos, con placas de superficie irregular en el arco. Dilatación sacular de la aorta supradiafragmática, mide 37 x 25 mm. Leve dilatación de arterias bronquiales derechas hasta 3,6 mm. No han aparecido linfonodos mediastínicos aumentados de tamaño. Superficies pleurales y pericardio sin alteraciones. Árbol traqueo-bronquial principal permeable. Se ha instalado un tubo endotraqueal con extremo distal a 36 mm de la carina. Engrosamiento difuso de las paredes bronquiales y tapones mucosos en la vía aérea distal, especialmente en las bases. Atelectasia de los segmentos basales de los lóbulos inferiores. Nódulos centrolobulillares en vidrio esmerilado periféricos en el segmento superior del lóbulo inferior izquierdo. Leve enfisema centrolobulillar y paraseptal axial bilateral, con bulas apicales de hasta 40 mm. Se ha instalado un catéter venoso central yugular derecho con extremo distal en vena cava superior. Sonda a través del esófago con extremo distal en estómago. Aumento de tamaño de la glándula tiroides, con un nódulo hipodenso en el lóbulo derecho de 6 mm. Sin lesiones óseas de carácter agresivo.

Impresión:
Examen sin evidencias de tromboembolismo pulmonar agudo. Atelectasia de lóbulos inferiores. Pequeño foco de bronquiolitis en el lóbulo inferior izquierdo. Ateromatosis aórtica, con placas de superficie irregular en el arco. Aneurisma sacular de aorta descendente. Brusca disminución de calibre de la arteria pulmonar para el LSD, con desarrollo de colaterales aortopulmonares y mínima dilatación del VD, hallazgos que pudieran reflejar tromboembolismo pulmonar crónico. Enfisema pulmonar. Bocio leve y pequeño nódulo tiroideo derecho.